Informe de TC de tórax

Descripción de hallazgos:
Examen técnicamente adecuado, con buena opacificación de la arteria pulmonar y sus ramas. Defectos de llene en el árbol arterial pulmonar compatibles con trombos en ramas segmentarias basales izquierdas para los segmentos antero medial y lateral. Tronco de la arteria pulmonar de 18 mm de diámetro. Cámaras cardiacas de tamaño conservado, con relación VD/VI < 1. Vasos mediastinicos de disposición normal. No se observan linfonodos mediastínicos aumentados de tamaño. Árbol traqueo-bronquial principal permeable. Pequeña banda de aspecto cicatricial apical derecha. Moderado derrame pleural bilateral asociado a condensación atelectásica de ambas bases pulmonares. Leve a moderado derrame pericardico.

Impresión:
Tromboembolismo pulmonar con compromiso de ramas segmentarias basales izquierdas. Moderado derrame pleural bilateral con condensación atelectásica bi basal. Leve a moderado derrame pericardico.